INFORME DE TC DE TÓRAX
DESCRIPCIÓN DE HALLAZGOS: Aorta de trayecto y calibre normal. No se observan imágenes de hematoma intramural ni flap de disección. Destaca un leve engrosamiento concéntrico y difuso de arco aórtico, aorta descendente y porciones visibles de la aorta abdomina, sin determinar estenosis. No se demostró dilataciones aneurismáticas. Se observan algunas placas parietales parcialmente calcificadas en aorta ascendente, descendente y arco aórtico. Medidas de la aorta: Anillo 19 mm. Sinusal 29 mm. Unión sinotubular 19 mm. Aorta ascendente 29 mm. Aorta descendente 22 mm. Arteria pulmonar de calibre normal. Tronco de 21 mm. Corazón de tamaño normal. Leve derrame pericárdico. No se observa linfonodos mediastínicos mayores a 10 mm. Árbol tráqueo bronquial permeable. Pulmones bien insuflados. No se observan imágenes de condensaciones ni nódulos. Leve enfisema centro-lobulillar difuso. Escaso patrón reticular, en las zonas más declives que puede estar en contexto de decúbito. No se observa derrame pleural. Esqueleto torácico sin lesiones evidentes.
IMPRESIÓN: Engrosamiento concéntrico difuso de la pared de la aorta torácica y abdominal sugerente de vasculitis. Leve derrame pericárdico. Enfisema pulmonar.